TC de tórax
Descripción de hallazgos: Árbol tráqueo-bronquial principal permeable. El tenue nódulo mediastínico visible en examen previo ha aumentado de tamaño, medía 6 mm y actualmente mide 17 mm. Ha aparecido otro nódulo que mide 13 mm, más caudal. El nódulo mediastínico retrosternal de 19 mm no presenta cambios de tamaño. Numerosos linfonodos mediastínicos superiores sin cambios. Corazón y grandes vasos sin variaciones. Parénquima pulmonar sin variaciones. Corazón de tamaño normal.
Impresión diagnóstica: Adenopatías mediastínicas.